TOMOGRAFÍA COMPUTADA DE TÓRAX

HALLAZGOS:
Árbol traqueo-bronquial permeable. Pulmones hipoinsuflados. No se observa imágenes de condensación ni nódulos pulmonares sospechosos. Enfermedad pulmonar difusa caracterizada por extensas bronquiectasias por tracción y panalización, de predominio periférico, que compromete todos los lóbulos pulmonares, con claro gradiente craneocaudal, se acompaña de leve vidrio esmerilado, este último significativamente menor que en examen previo. El compromiso fibrótico impresiona de leve mayor cuantía, especialmente en las bases pulmonares. Leve enfisema paraseptal. Corazón de tamaño levemente aumentado, por leve crecimiento de la aurícula izquierda. No se observa derrame pleural. Ateromatosis aórtica y de arterias coronarias. Tronco pulmonar de calibre levemente aumentado que mide aproximadamente 31 mm. Resto de los grandes vasos mediastínicos de calibre y trayecto normal. Linfonodos mediastínicos aumentados de tamaño ubicados a nivel paratraqueal derecho e izquierdo, paraaórtico, subaórtico y paraesofágicos derechos y hiliar izquierda hasta 13 mm, algunos levemente calcificados. Foco de enostosis en el cuerpo vertebral de T11 lesiones hiperdensas en el cuerpo vertebral T3 de aspecto no agresivo, que no han variado. Pequeña hernia hiatal por deslizamiento.

IMPRESIÓN:
Hallazgos compatibles con fibrosis pulmonar, con patrón de UIP, con leve progresión. Adenopatías mediastínicas e hiliares izquierdas. Aumento leve de diámetro de la arteria pulmonar. Ateromatosis aortocoronaria. Pequeña hernia hiatal.